Tomografía computada de tórax
Hallazgos: Árbol traqueo-bronquial principal permeable. Pulmones sin imágenes de condensación. Nódulo pulmonar en la língula de 3 mm (imagen 162) y nódulo de 4 mm en segmento antero medial del lóbulo inferior izquierdo (imagen 237), sin cambios. No se observan nuevos nódulos. Superficies pleurales y pericardio sin alteraciones. Corazón de tamaño normal. Grandes vasos mediastínicos de trayecto y calibre normales. Tronco venoso izquierdo de pequeño calibre y flujo colateral venoso a través de mediastino y perivertebral hacia la vena ácigos. No se observan linfonodos mediastínicos mayores de 10 mm. Esqueleto torácico sin lesiones traumáticas ni destructivas.
Impresión: Nódulos pulmonares estables de tamaño. Estenosis de tronco venoso izquierdo.